TC de tórax

Hallazgos:
Artefacto de movimiento respiratorio hacia las bases, que disminuye la calidad de imagen. Ascenso de la cúpula frénica izquierda. No se observa focos de condensación ni nódulos pulmonares de carácter sospechoso. Trazas de enfisema centroacinar. Vidrio esmerilado y bandas parenquimatosas bibasales, que pudieran ser hipoventilatorias. Pequeños nódulos hipodensos tiroideos bilaterales. Grandes vasos mediastínicos permeables y de calibre conservado. Placas de ateroma calcificadas parietales aórticas. Corazón de tamaño normal, no se observa derrame pericárdico. Tampoco derrame pleural. No se observan linfonodos mediastínicos mayores de 10 mm. Material de artrodesis en columna cervical inferior.

Impresión:
Ateromatosis aórtica. Pequeños nódulos tiroideos.